TC de tórax
Hallazgos: Traquea y bronquios principales permeables y de calibre normal. En el presente control se observa condensación en el segmento posterior del lóbulo superior derecho que se extiende hacia el segmento superior del lóbulo inferior. También se observa un pequeño foco de relleno alveolar en el segmento ápico posterior del lóbulo superior izquierdo. Estos focos estaban presentes en estudio previo. Han regresado las condensación de los segmentos basales de los lóbulos inferiores. Leve derrame pleural bilateral asociado a bandas atelectásicas subpleurales. En lóbulos superiores se aprecia aumento de densidad en vidrio esmerilado. Grandes vasos de configuración y calibre normal. Corazón de tamaño normal. No se observan linfonodos hiliares o mediastínicos aumentados de tamaño.
Impresión: Disminución de los focos de condensación en segmentos basales de lóbulos inferiores al comparar con estudio previo. Condensación en el segmento posterior del lóbulo superior, superior del lóbulo inferior derecho y ápico posterior izquierdo que estaban presentes en estudio previo. Las opacidades en vidrio esmerilado pueden corresponder a edema. Leve derrame pleural bilateral.